Tomografía computada de tórax

Descripción de hallazgos:
Árbol tráqueo-bronquial principal permeable. No se observa imágenes de condensación. Atelectasia subsegmentaria en lóbulo medio. Nódulo de 3 mm en el segmento basal posterior del lóbulo inferior derecho (imagen 262), sin cambios respecto a examen previo. No han aparecido nuevos nódulos. Superficies pleurales y pericardio sin alteraciones. Corazón de tamaño normal. Grandes vasos mediastínicos de trayecto y calibre conservado. Reservorio de quimioterapia en tejido celular subcutáneo en la región supraclavicular derecha, con extremo distal en vena cava superior. No se observa linfonodos mediastínicos aumentados de tamaño. Esqueleto torácico sin lesiones traumáticas ni destructivas. Nódulos tiroideos bilaterales, sin cambios.

Impresión diagnóstica:
Pequeño nódulo pulmonar basal derecho, sin cambios respecto a examen previo. Nódulos tiroideos, sin cambios.